TC de tórax

Antecedentes clínicos:
Síndrome mielodisplásico, estudio de trasplante.

Hallazgos:
Vía aérea principal permeable. No se observa focos de condensación ni nódulos pulmonares sospechosos. No se identifica derrame pleural. Grandes vasos mediastínicos de calibre normal. Corazón de tamaño normal, no se observa derrame pericárdico. Linfonodos mediastínicos de tamaño normal. Esqueleto torácico sin lesiones traumáticas destructivas.

Impresión diagnóstica:
Sin hallazgos patológicos.